TC de tórax
Descripción de hallazgos: Se obtiene contraste adecuado del tronco de la arteria pulmonar y sus ramas. No se observa defectos de llene sugerentes de trombos. Derrame pleural bilateral de leve a moderada cuantía. Bandas atelectásicas en los lóbulos inferiores. Hernia hiatal paraesofágica. Sonda transesofágica con su extremo distal acodado a nivel del cardias. Tubo endotraqueal en posición adecuada. Línea venosa en vena cava superior. Puentes aortocoronarios. Asas de alambre de esternotomía media.
Impresión: Examen negativo para tromboembolismo pulmonar. Hernia paraesofágica.